TC de tórax

Hallazgos:
Árbol tráqueo-bronquial principal permeable. Grandes vasos mediastínicos de trayecto y calibre normal. Escasas placas ateromatosas calcificadas en las paredes aorticas. Enfisema centro lobulillar y paraseptal, con una bula apical derecha de 4,8 cm de diámetro. No se observa derrame pleural. No se observa linfonodos mediastínicos aumentados de tamaño. Corazón de tamaño normal. Calcificaciones en arterias coronarias.

Impresión:
Escaso enfisema. Ateromatosis calcica aortica